INFORME DE TC DE TÓRAX
HALLAZGOS: En el territorio vascular pulmonar se observan defectos de llene para arterias segmentarias en el lóbulo inferior derecho y para la língula, compatible con trombos. El tronco de la arteria pulmonar principal mide 22 mm. Corazón de tamaño normal. La relación ventrículo derecho - ventrículo es menor de 1. Aorta de trayecto y calibre conservado. Linfonodos hiliares y mediastínicos normales. Traquea y bronquios permeables de calibre normal. No se observan focos de condensación ni derrame pleural.
IMPRESIÓN: Hallazgos compatibles con tromboembolismo pulmonar sin signos de sobrecarga ventricular derecha.